INFORME DE TC DE TÓRAX
DESCRIPCIÓN DE HALLAZGOS: Grandes vasos del mediastino de calibre conservado. Extensas placas de ateroma parietales calcificadas aórticas y en troncos supraaórticos, con compromiso de los senos de Valsalva, arco aórtico y aorta descendente pero sin placas calcificadas en la aorta ascendente. Corazón de tamaño conservado. Extensas calcificaciones en arterias coronarias. No se observa derrame pericárdico. Linfonodos mediastínicos de tamaño normal. No se identifica derrame pleural. Vía aérea principal permeable. No se observa focos de condensación ni nódulos pulmonares sospechosos. Esqueleto torácico sin lesiones destructivas. Cálculos calcificados en ambos senos renales, a derecha de 4 mm y a izquierda de 3 mm.
IMPRESIÓN: Ateromatosis aortocoronaria y de troncos supraaórticos. Nefrolitiasis bilateral.